Hallazgos: Arbol tráqueo bronquial principal permeable. En el parénquima pulmonar persisten, sin variaciones significativas tres pequeños nódulos pulmonares, uno de 5 mm., de base pleural en el segmento apical del lóbulo superior derecho, otro de 3 mm. segmento ápico posterior del lóbulo superior izquierdo y un tercero de 3 mm. en segmento lingular inferior, que no han variado significativamente respecto a control previo. No observo áreas de condensación ni signos de compromiso intersticial. En el mediastino no se demuestra adenopatías. Persiste un quiste pericárdico en el ángulo cardiofrénico derecho, sin variación. No observo otras alteraciones pericárdicas. Corazón de tamaño normal.
Impresión: Control de Ca de mama, sin variaciones significativas respecto a control previo.